TC de tórax

Descripción de hallazgos:
No se observa cambios en las zonas de atenuación en vidrio esmerilado y patrón reticular de distribución preferentemente periférica que compromete ambos pulmones. En algunas zonas presenta signos sugerentes de de desarrollo de fibrosis, lo que no ha avanzado. Persisten algunas pequeñas formaciones quísticas en el espesor de este compromiso, sin las características de panal El árbol traqueo bronquial principal se observa permeable. Las estructuras vasculares mediastínicas no presentan alteraciones salvo algunas placas calcificadas en las paredes aórticas. No observo linfonodos mediastínicos aumentados de tamaño. Corazón de tamaño normal. Leve derrame pericárdico laminar.

Impresión:
Enfermedad pulmonar difusa con vidrio esmerilado como patrón predominante. Los diagnósticos diferenciales principales a considerar son NSIP y neumonia descamativa. La presencia de pequeños quistes en el espesor de las áreas comprometidas apoya mas la ultima alternativa.